TC de tórax

Hallazgos:
Árbol tráqueo-bronquial principal permeable. Cambios post-quirúrgicos a nivel de tercio proximal de traquea. Grandes vasos mediastínicos de trayecto y calibre normal. Placas cálcicas parietales marginales en aorta. Pulmones bien insuflados, sin imágenes de condensación. No se observa derrame pleural. No se observa linfonodos mediastínicos aumentados de tamaño. Corazón de tamaño normal.

Impresión:
Examen sin evidencia de compromiso torácico.